TC de tórax

Hallazgos:
Vía aérea principal permeable. No se observa focos de condensación. El nódulo sólido peribroncovascular del segmento anterior del lóbulo superior izquierdo mide 12 mm (previo 11 mm). No han aparecido otros nódulos. Persiste enfermedad pulmonar intersticial difusa con algunos elementos de fibrosis, estable en cuanto a su extensión. No se observa derrame pleural ni nódulos en la superficie pleural. Grandes vasos mediastínicos permeables. El tronco arteria pulmonar mide 30 mm. Placas de ateroma parcialmente calcificadas en la aorta. Corazón de tamaño normal. No se observa derrame pericárdico. No se identifica linfonodos mediastínicos mayores de 10 mm. Reservorio de quimioterapia en hemitórax derecho con extremo distal de catéter insinuado en aurícula derecha. Pequeña hernia hiatal por deslizamiento. Esqueleto torácico sin lesiones infiltrativas.

Impresión:
Estabilidad del nódulo pulmonar de lóbulo superior izquierdo y de la enfermedad pulmonar difusa. Resto sin cambios significativos.